Hallazgos:
Árbol tráqueo-bronquial principal permeable. Grandes vasos mediastínicos de trayecto y calibre normal. Pulmones bien insuflados, sin sombras de condensación. El nódulo del segmento basal posterior del lobulo inferior derecho prácticamente ha desaparecido, transformándose en una densidad lineal de aspecto residual. No se observa derrame pleural. No se observa linfonodos mediastínicos aumentados de tamaño. Corazón de tamaño normal.

Impresión:
Transformación del nódulo pulmonar a imagen lineal de aspecto residual, de lo que se desprende que correspondía a manifestación de su tromboembolismo pulmonar.